HALLAZGOS:
Tráquea y bronquios principales permeables. Enfisema centrolobulillar y paraseptal de predominio en ambos lóbulos superiores y basal derecho. Nódulo de 18 mm con densidad grasa en el LID (imagen 171), sin cambios significativos. Nódulo de 3 mm en el segmento anterior del lóbulo superior derecho (imagen 154), sin cambios. Ha aparecido un nódulo solido de 3 mm en el segmento anterior del LSD (imagen 132). Corazón de tamaño normal. Pericardio normal. Aterosclerosis aórtica y coronaria. La aorta ascendente mide 37 mm y la descendente 31 mm. Dilataciones aneurismáticas de la aorta descendente, la mayor de ellas ha aumentado a 40 mm (medía 36 mm). Tronco de la arteria pulmonar de calibre normal, mide 27 mm. Los engrosamiento pleurales no presentan variaciones, el mayor en relación al arco anterior de la 3a costilla izquierda. Escasos elementos de fibrosis cortical en el lóbulo inferior derecho sin cambios. No se observan linfonodos mediastínicos aumentados de tamaño. Esqueleto torácico sin alteraciones.

IMPRESIÓN DIAGNÓSTICA:
Nódulo pulmonar derecho compatible con hamartoma, sin cambios significativos. Los dos nódulos pulmonares en control permanecen estables cumpliendo criterio de benignidad (sin cambios en más de dos años de seguimiento). Nódulo sólido de aparición reciente en el LSD. Enfisema pulmonar. Leve aumento de la dilatación aneurismática de la aorta descendente. Placas pleurales bilaterales, sin cambios significativos.